Tomografía computada de tórax

Hallazgos:
Tráquea y bronquios principales permeables. No se observan focos condensación. Pequeños nódulos pulmonares calcificados, benignos. Pequeñas y tenues opacidades en vidrio esmerilado periféricas en todos los lóbulos. No se observa derrame pleural. La aorta ascendente mide 42 mm de diámetro en este estudio no gatillado. Ateromatosis de vasos supraaórticos y aorta. Corazón de tamaño normal, sin derrame pericárdico. Extensas calcificaciones coronarias y algunas en el plano valvular aórtico. No se observan linfonodos mediastínicos mayores a 10 mm. Linfonodos diafragmática anterior derecho de 8 mm. Lesión lítica en la metáfisis proximal humeral derecha de 34 x 18 mm, sin compromiso cortical, reacción perióstica ni componente de partes blandas. Adyacente a ella se identifica una lesión esclerótica de bordes radiados de 5 mm y 950 UH, con características de foco de enostosis. Secuelas de fracturas en segmentos anteriores de arcos costales derechos. Ginecomastia bilateral.

Impresión diagnóstica:
Examen sin evidencia de diseminación en el tórax. Pequeñas opacidades pulmonares en vidrio esmerilado bilaterales, que pueden tener un origen inflamatorio. Dilatación de la aorta ascendente. Ateromatosis aortocoronaria y de vasos supraaórticos. Lesión lítica humeral derecha de aspecto no agresivo, considerar displasia fibrosa, se sugiere estudio dirigido.